TC DE TÓRAX
DESCRIPCIÓN DE HALLAZGOS: Árbol traqueo-bronquial principal permeable. Extensas colecciones hidroaéreas que ocupan el mediastino posterior, con presencia de gas que se extiende a nivel de la emergencia de la arteria subclavia nivel del arco aórtico y caudalmente diseca los planos prolongándose hasta la fosa renal derecha. La colección de mayor tamaño mide 180 x 90 x 150 mm en sus diámetros mayores transverso, anteroposterior y cefalocaudal, se extiende en un plano anterior a la aorta descendente desplazada del saco pericárdico hacia anterior y determinan atelectasias de probable carácter pasivo en ambas bases pulmonares. Una colección más pequeña para esofágica derecha en situación posterior la confluencia de las venas pulmonares mide aproximadamente 29 líneas de los en su diámetro mayor transverso y desplaza el esófago levemente izquierda. Foco de atenuación en vidrio esmerilado más evidentes en el hemitórax izquierdo. Derrame pleural loculado más evidente a izquierda. Corazón de tamaño normal. Grandes vasos mediastínicos de trayecto y calibre normales. No se observan linfonodos mediastínicos aumentados de tamaño. Esqueleto torácico sin lesiones.
IMPRESIÓN: Extensa mediastinitis probablemente secundaria a perforación esofágica. Empiema pleural bilateral.